TC DE TÓRAX
DESCRIPCIÓN DE HALLAZGOS: Cánula de traqueostomía 47 mm de la carina, bien posicionada. Escasas secreciones traqueales distal a la cánula. Sin cambios significativos en el engrosamiento nodular difuso de la pared traqueal, con algunas calcificaciones y respeto de la membrana posterior. Persiste el extenso compromiso pulmonar bilateral, predominando actualmente focos de relleno alveolar en lóbulos superiores que tienden a agruparse en condensaciones tanto en la periferia como peribronquiales. Hacia los lóbulos inferiores, en lóbulo medio y en língula han aumentado las imágenes de condensación, siendo de predominio peribroncovasculares. Se asocia engrosamiento de los septos y leve disminución del volumen pulmonar. Se ha agregado leve derrame pleural izquierdo y laminar derecho. Dilatación del tronco de la arteria pulmonar que mide 36 mm. Dilatación de cavidades cardíacas izquierdas, con calcificación en el plano del anillo mitral. Pericardio fino, sin derrame. Linfonodos en mediastino menores de 10 mm. Sonda enteral cursando por esófago torácico, con extremo distal infradiafragmático. Vías venosas derechas en vena cava superior. Esqueleto torácico sin lesiones agresivas.
IMPRESIÓN: Progresión de las opacidades pulmonares bilaterales en densidad y extensión, predominando actualmente las imágenes de condensación peribronquiales y leve disminución del volumen pulmonar. Dilatación del tronco de la arteria pulmonar. Cardiomegalia, con signos de crecimiento de las cavidades izquierdas y calcificación del plano mitral. Pudiera estar en contexto de valvulopatía mitral. Ha aparecido leve derrame pleural bilateral. Engrosamiento nodular parietal traqueal ya conocido, sin cambios. Resto sin nuevos hallazgos.